Hallazgos:
Árbol tráqueo-bronquial principal permeable. Grandes vasos mediastínicos de trayecto y calibre normal, con extensas calcificaciones parietales de aorta, grandes vasos supraaórticos y arterias coronarias. La aorta ascendente mide 29 mm y la descendente 27 mm. La arteria pulmonar principal mide 20 mm. Pulmones bien insuflados, sin sombras de condensación. Nódulo de 2 mm calcificado en el segmento anterior del LSD, de naturaleza benigna. Nódulo de 2.5 mm en el segmento apicoposterior del LSI, calcificado, de naturaleza benigna. No se observa derrame pleural. No se observa linfonodos mediastínicos aumentados de tamaño. Corazón de tamaño normal. Bocio multinodular, con calcificaciones en su interior

Impresión diagnóstica:
Granulomas calcificados. Ateromatosis aortica y coronaria. Bocio multinodular, con calcificaciones intratiroideas.